Hallazgos: Tráquea y bronquios de calibre normal. Bandas fibroretractiles asociadasa bronquiectasias quísticas y cilíndricas en segmentos basales del lóbulo inferior derecho. No se han agregado lesiones nodulares pulmonares ni áreas de condensación. No se observa derrame pleural. Corazón de tamaño y configuración normales. Arteria pulmonar de calibre normal. Aorta de calibre y trayecto normales, con placa ateroma calcificadas en las paredes. Reservorio de quimioterapia pectoral derecho, con extremo distal de catéter en vena cava superior. Menor calibre de las venas yugular interna y braquiocefálica derechas, posiblemente secuelar trombótico. No se identifica adenopatías en mediastino. No se observa adenopatías. Múltiples fracturas antiguas en arcos costales anteriores bilaterales. No se han agregado lesiones óseas destructivas.
Impresión: Examen sin evidencias de diseminación al tórax por su enfermedad base. Ateromatosis aórtica.